TC DE TÓRAX

HALLAZGOS:
Árbol tráqueo-bronquial principal permeable. Se observa un pequeño nódulo de 3 mm en el segmento ápico-posterior del lóbulo superior derecho, adyacente a un fino engrosamiento pleural, de aspecto cicatricial. Se observa otro discreto engrosamiento pleural de predominio posterior basal izquierdo. Algunos septos engrosados de predominio apical bilateral. No se observan imágenes de condensación, derrame pleural ni neumotórax. No se observa linfonodos mediastínicos aumentados de tamaño. Grandes vasos mediastínicos de calibre y trayecto normal. La aorta ascendente mide 30 mm y el tronco de la arteria pulmonar mide 28 mm. Corazón de tamaño normal. Pericardio fino. En el segmento torácico anterior adyacente a la articulación manubrio-clavicular en el espesor del subcutáneo se observa una colección hidroaérea de pared fina de 24 x 14 x 36 mm. Calcificación de los cartílagos costales. No se observan lesiones óseas destructivas en el esqueleto torácico. Adenopatías del ligamento gastrohepático hasta 11 mm. Tiroides difusamente aumentado de tamaño.

IMPRESIÓN:
Colección subcutánea supraesternal. Pequeño nódulo pulmonar derecho, asociado a discreto engrosamiento pleural adyacente, de aspecto cicatricial secuelar. Adenopatías del ligamento gastrohepático, inespecíficas. Bocio difuso .